Informe de TC de tórax
Descripción de hallazgos: Raíz aórtica de morfología tricúspide, con los siguientes diámetros: Anillo: 23 mm. Senos: 32 mm. Unión seno tubular: 30 mm. Aorta ascendente tubular de 33 mm. Se observa ateroma con placas parcialmente calcificadas en el arco aórtico y segmento descendente de la aorta torácica. Persiste una placa ulcerada en el origen de la subclavia izquierda, cuyo tamaño y demás características no han variado respecto a estudio previo, ambas subclavias permeables. Arteria pulmonar de calibre normal, permeable al igual que sus ramas principales. Corazón aumentado de tamaño con dilatación de aurícula izquierda. Calcificación severa de arterias coronarias. Puente mamaria interno izquierdo y aortocoronario para rama circunfleja permeables. Pericardio fino y sin derrame, superficies pleurales normales, sin derrame pleural. Sutura de alambre de esternotomía consolidada. Tráquea y bronquios principales permeables. Pulmones insuflados, sin imagen de consolidación. Fina banda de atelectasia en ambas bases pulmonares. Los nódulos pulmonares inferiores a 5 mm descritos en estudio previo no han variado. No se demostró lesiones óseas destructivas en el tórax.
Impresión diagnóstica: Ateromatosis de la aorta torácica de predominio en el arco, placa ulcerada estable en origen de la subclavia izquierda. Cardiopatía coronaria tratada con cirugía. Pequeños nódulos pulmonares de aspecto indeterminado, estables.